Tomografía computada de tórax
Hallazgos: Examen técnicamente adecuado, con buena opacificación de la arteria pulmonar y sus ramas. No se observan defectos de llene en el árbol arterial pulmonar compatibles con trombos. Tronco de la arteria pulmonar de 24 mm de diámetro. Cámaras cardiacas de tamaño conservado, con relación VD/VI < 1. Grandes vasos mediastínicos sin alteraciones. Escasas placas ateromatosas calcificadas en el arco aórtico. No se observan linfonodos mediastínicos aumentados de tamaño. Árbol traqueobronquial principal permeable. Escaso enfisema paraseptal apical. Han aumentado los focos de condensación, con distribución predominantemente peribroncovascular y en la língula, marginados por vidrio esmerilado. Nódulo de 7 mm con escaso vidrio esmerilado periférico peribroncovascular en el segmento posterior del lóbulo superior derecho, sin cambios. Leve a moderado derrame pleural bilateral. Atelectasias pasivas bibasales. Discreto engrosamiento pleural apical bilateral, sin cambios. Esqueleto torácico sin evidencia lesiones infiltrativas. Calcificación nodular de 6 mm en lóbulo hepático derecho, inespecífica. Disminución difusa de la densidad hepática compatible con esteatosis.
Impresión: Examen sin evidencia de tromboembolismo pulmonar. Condensaciones bilaterales de predominio peribroncovascular, marginadas por vidrio esmerilado de aspecto inflamatorio-infeccioso, que han progresado significativamente respecto a estudio previo. Leve a moderado derrame pleural bilateral. Resto del estudio sin cambios.